TC de tórax
Hallazgos: Se logra buena opacificación de la arteria pulmonar y sus ramas principales, no identificando defectos de llene sugerentes de tromboembolismo. Corazón de tamaño normal, con adecuada relación de las cámaras ventriculares. Tronco de la arteria pulmonar de calibre normal, mide 25 mm. Vía aérea central principal permeable. Aumento de la densidad y leve mayor extensión de las opacidades parenquimatosas bilaterales, con mayor presencia de las imágenes de condensación respecto a estudio previo. No ha aparecido derrame pleural. Resto del examen sin nuevos hallazgos.
Impresión diagnóstica: Estudio sin signos de tromboembolismo pulmonar. Control de neumonía covid 19 conocida, con progresión de las opacidades pulmonares bilaterales.